TC de tórax
Descripción de hallazgos: Se obtiene adecuada opacificación de grandes vasos. La raiz aórtica mide 2.08 cm. a nivel del anillo, 3,03 cm en su porción sinusal y 2,5 cm en su porción sino-tubular. La aorta ascendente alcanza un diámetro máximo de 3.5 cm. en su tercio medio y 2,8 cm proximal a la emergencia del tronco braquiocefálico. Aorta descendente tiene diámetro de 2,5 cm. en su porción proximal, inmediatamente después de la emergencia de la arteria subclavia, conservando un calibre normal hacia distal. Algunas calcificaciones parietales en cayado aórtico y aorta descendente. Arteria pulmonar de trayecto y calibre conservado. Pulmones bien insuflados. Mínimas áreas de atelectasia en el lóbulo inferior izquierdo en región adyacente a grandes osteofitos de vértebras torácicas. No se observa derrame pleural. No se observan linfonodos mediastínicos mayores a 10 mm. Corazón de tamaño normal. No se observa derrame pericárdico. Esófago distendido, con contenido líquido, se observa hernia hiatal por deslizamiento. Arbol tráqueo bronquial principal permeable.
Impresión: Ateromatosis calcica aortica. No se observa aneurisma aortico. Hernia hiatal. Espondiloartrosis de columna torácica.